Tomografía computada de tórax

Hallazgos:
Árbol traqueo-bronquial principal permeable. Pulmones adecuadamente insuflados, sin imágenes de condensación. Nódulo pulmonar paracisural de 2 mm en el segmento superior del LID, subpleural de 3 mm en el segmento basal lateral del LII y otros dos de 4 y 2 mm en el mismo segmento, todos sin cambios respecto a examen previo. Superficies pleurales y pericardio sin alteraciones. Corazón de tamaño normal. Grandes vasos mediastínicos de trayecto y calibre normales. Reservorio de quimioterapia en región pectoral derecha, con catéter yugular derecho con su extremo en aurícula derecha. No se observan linfonodos mediastínicos aumentados de tamaño. Esqueleto torácico sin lesiones.

Impresión:
Pequeños nódulos pulmonares de naturaleza indeterminada, estables respecto a control previo